Informe de TC de tórax

Hallazgos:
Cambios postquirúrgicos, identificando algunos clips quirúrgicos en mediastino donde antes se localizaban las adenopatías paratraqueales inferiores izquierdas, las cuales en control actual ya no son visibles. No se identifican otras adenopatías mediastínicas ni hiliares. Tráquea y bronquios principales permeables, de calibre normal. Pulmones sin imágenes de condensación ni nódulos sospechosos. Superficies pleurales y pericardio sin alteraciones. Corazón de tamaño normal. Grandes vasos mediastínicos de trayecto y calibre normal. Esqueleto torácico sin lesiones infiltrativas ni traumáticas evidentes.

Impresión diagnóstica:
Cambios postquirúrgicos de resección de adenopatías mediastínicas, actualmente sin evidencia de diseminación.